TC DE TÓRAX
HALLAZGOS: Árbol traqueo-bronquial principal permeable. Engrosamiento de las paredes bronquiales. Ha desaparecido la opacidad focal en el segmento posterior del LSD descrito en el estudio previo. Extenso enfisema centrolobulillar y paraseptal, con bulas de predominio en los lóbulos superiores, sin cambios. Pulmones sin imágenes de condensación ni nódulos sospechosos. Superficies pleurales y pericardio sin alteraciones. Corazón de tamaño normal. Ateromatosis calcificada aórtica y coronaria. Grandes vasos mediastínicos de trayecto y calibre normales. Placas calcificadas aorticas. No se observa adenopatías mediastínicas ni hiliares aumentadas de tamaño. Esqueleto torácico sin lesiones traumáticas ni infiltrativas evidentes.
IMPRESIÓN: Resolución de opacidad focal del LSD descrita en estudio previo. Enfisema pulmonar severo, sin cambios. Ateromatosis calcificada aortica y coronarias.